TC de tórax
Hallazgos: Vía aérea principal permeable, con algunas secreciones traqueales. Parénquima pulmonar visible sin imágenes de relleno alveolar ni nódulos pulmonares sospechosos. Pigtail pleural en el aspecto posterobasal de la cavidad pulmonar derecha. Si bien persiste la imagen de condensación - atelectasia del lóbulo inferior derecho y la atelectasia parcial del lóbulo medio, se observa leve mayor expansión pulmonar y disminución del derrame pleural ipsilateral, siendo aún de severa cuantía. En este contexto no se identifican imágenes categóricas de masas. Se ha agregado moderado derrame pleural izquierdo, con atelectasias subsegmentarias en segmentos basales lateral y posterior del lóbulo inferior izquierdo. No se observan engrosamientos pleurales nodulares de aspecto sospechoso. No se observa derrame pericárdico. Calcificaciones pericárdicas y corazón aumentado de tamaño con crecimiento de ambas aurículas. Calcificaciones en los planos valvular aórtico y del anillo mitral. Grandes vasos mediastínicos de calibre normal. Ateromatosis calcificada aortocoronaria y de vasos supraaórticos. Imagen de trombosis parcial y de aspecto reciente en de la vena yugular derecha. Se ha instalado dispositivo de marcapasos, con extremo distal de la sonda que impresiona perforar la pared de la región apical del VD. No se asocia a derrame pericárdico significativo ni cambios de atenuación de la grasa epipericárdica. Resto del estudio sin cambios relevantes.
Impresión: Severo derrame pleural derecho, de menor cuantía respecto a estudio previo. Persisten las imágenes de condensación - atelectasia del campo pulmonar derecho, sin cambios significativos . En particular no se observan imágenes categóricas de masas pulmonares ni engrosamientos pleurales sospechosos. Se ha agregado moderado derrame pleural izquierdo. Calcificaciones pericárdicas asociado a dilatación biauricular, hallazgos que plantean la posibilidad de pericarditis constrictiva. Extensas calcificaciones en el plano del anillo mitral. Ateromatosis aortocoronaria y de vasos supraaórticos.